Tomografía computada de tórax
Hallazgos: Se compara con examen de Diciembre del 2012. Árbol tráqueo-bronquial principal permeable. Grandes vasos mediastínicos de trayecto normal. El tronco de la arteria pulmonar a nivel de su bifurcación mide 33mm. Calcificaciones parietales en el arco aórtico y origen de los troncos supraaorticos. Pulmones bien insuflados, sin imágenes de condensación. Atelectasia subsegmentaria lingular. Nódulos en vidrio esmerilado ubicados en el segmento posterior y en el anterior del LSD, de 7 y 4 mm respectivamente. Nódulo en el segmento apical del LSD, de 2 mm. Nódulo ubicado en el segmento basal lateral del LII, de 4 mm. Nódulo subpleural en el segmento ápico posterior del LSI, de 3 mm calcificado. No se observa derrame pleural. Linfonodos mediastínicos aumentados de tamaño. Corazón de tamaño aumentado. Válvula mitral protésica. Alambres de esternotomia indemnes.
Impresión: Control de cáncer de ampolla de Vater. Nódulos pulmonares bilaterales de naturaleza indeterminada, estables. Aumento de tamaño de linfonodos mediastínicos. Atelectasia subsegmentaria lingular. Aumento del tamaño cardiaco.